Hallazgos:
Árbol traqueo bronquial principal permeable. Parénquima pulmonar de estructura conservada, sin focos de condensación ni nódulos pulmonares mayor a 3 mm. Grandes vasos mediastínicos de calibre normal. Corazón de tamaño normal. Pericardio sin alteraciones. No se observa linfonodos mediastínicos mayores a 10 mm. Esqueleto torácico sin alteraciones.

Impresión:
Examen sin hallazgos de significado patológico.